INFORME DE TC DE TÓRAX

HALLAZGOS:
Examen técnicamente adecuado, con buena opacificación de la arteria pulmonar y sus ramas. No se observan defectos de llene endovasculares en el árbol arterial pulmonar compatibles con trombos. Tronco de la arteria pulmonar de 29 mm de diámetro. Relación VD/VI < 1. Ambos valores en rango normal. Grandes vasos mediastínicos sin alteraciones. Linfonodos mediastínicos de tamaño normal. Corazón de tamaño normal. Superficies pleurales y pericardio sin alteraciones. Árbol traqueo-bronquial principal permeable. Pulmones adecuadamente insuflados, con pequeña atelectasia basal subsegmentaria izquierda. Signos de fracturas antiguas en el aspecto anterior de las costillas 4°, 5° y 7° derechas. Signos de fracturas recientes de arcos costales derechos 5, 6, 7, y 8.

IMPRESIÓN:
Estudio sin evidencias de tromboembolismo pulmonar. Pequeña atelectasia basal subsegmentaria izquierda. Signos de fracturas antiguas en el aspecto anterior de las costillas 4°, 5° y 7° derechas. Signos de fracturas recientes de arcos costales derechos 5, 6, 7, y 8.